Tomografía computada de tórax
Hallazgos: Vía aérea principal permeable. Engrosamiento parietal bronquial difuso, sin cambios. Enfisema paraseptal sustancial y centroacinar moderado, sin cambios. Disminución de tamaño del foco de condensación del lóbulo superior derecho respecto a estudio de agosto de 2020, actualmente mide 46 x 15 mm (antes 63 x 44 mm) y presenta a retracción del parénquima y la pleura adyacentes. Resolución de los focos de vidrio esmerilado perilesionales. No observo nuevas opacidades pulmonares. Bronco estenosis proximal del lóbulo medio, sin cambios. No se observa derrame pleural ni pericárdico. Corazón de tamaño normal, cicatriz de infarto infero inferolateral del VI. Ateromatosis coronaria. Grandes vasos mediastínicos permeables y de calibre normal. Ateromatosis aórtica, con pequeña placa ulcerada en la porción descendente, y de vasos supraaórticos. Dilatación de arteria bronquial derecha a la altura de T6, sin cambios. No se observan linfonodos mayores de 10 mm. No han aparecido lesiones óseas de aspecto agresivo. Nódulo tiroideo izquierdo, de similar tamaño.
Impresión: Disminución de tamaño del foco de condensación y resolución de las opacidades en vidrio esmerilado del lóbulo superior derecho. Dada su evolución, considerar etiología infecciosa como primera posibilidad. Cicatriz infarto inferolateral del VI. Ateromatosis aortocoronaria y de vasos supraaórticos, con pequeña placa ulcerada en la aorta descendente. Resto del estudio sin cambios.